Hallazgos: A nivel de la bifurcación de la arteria pulmonar derecha se observa un defecto intraluminal, compatible con trombo, el cual se extiende hacia las ramas lobares superior e inferior, ocupando parcialmente el lumen, las ramas segmentarias comprometidas se observan discretamente dilatadas. En el parénquima pulmonar se observa una opacidad mal delimitada en vidrio esmerilado, a nivel del segmento apical del lóbulo superior derecho. Se observa cuatro nódulos pulmonares, un nódulo de 1.3 mm en el segmento anterior del lóbulo superior izquierdo, un nódulo de 2.4 mm en segmento anterior del lóbulo superior derecho, un nódulo de 4.8 mm en segmento basal lateral del lóbulo inferior derecho, adyacente al plano cisural, un nódulo de 2.1 mm en segmento basal lateral del lóbulo inferior izquierdo. En el mediastino se observa un linfonodo de 1 cm en ubicación paratraqueal baja en la línea media. El tronco de la arteria pulmonar es de calibre normal. No observo dilatación de las arterias bronquiales. Aorta torácica de calibre normal. Corazón de tamaño normal. No observo alteraciones del pericardio. No hay derrame pleural.
Impresión: Tromboembolismo pulmonar, sin signos de sobrecarga del ventrículo derecho ni de hipertensión pulmonar. Pequeños nódulos pulmonares de aspecto tomográfico indeterminado. Adenopatía mediastínica.